TC DE TÓRAX
DESCRIPCIÓN DE HALLAZGOS: En el territorio vascular pulmonar no se observan focos de llene que sugieran tromboembolismo. El tronco de la arteria pulmonar principal mide 20 mm. Corazón de tamaño normal. La relación ventrículo derecho-ventrículo izquierdo es menor de uno. Aorta torácica de calibre conservado. Placa de ateroma calcificada en la pared aórtica. Tráquea y bronquios permeables, de calibre conservado. Parénquima pulmonar de estructura normal, sin focos de condensación ni nódulos mayores de 3 mm.
IMPRESIÓN: Examen sin hallazgos sugerentes de tromboembolismo pulmonar. Ateroesclerosis aórtica.